Informe de TC de tórax

Descripción de hallazgos:
Vía aérea central permeable. Leve dilatación bronquial cilíndrica bilateral. No se observan focos de condensación ni nódulos sospechosos. Nódulo sólido de 3 mm en el segmento basal lateral del lóbulo inferior izquierdo (imagen 218). Banda atelectásica basal izquierda. Leve enfisema paraseptal y trazas de enfisema centroacinar. Superficies pleurales sin alteraciones. Corazón de tamaño normal. Leve cantidad de líquido pericárdico. Grandes vasos mediastínicos de trayecto y calibre normal. Placas de ateroma cálcicas en arco aórtico. Adenopatías prevasculares de hasta 14 mm, paratraqueales superiores derechas de hasta 20 mm, paratraqueales superiores izquierdas hasta 12 mm y paratraqueal inferior derecha de hasta 10 mm. Adenopatías cervicales inferiores bilaterales de hasta 15 mm. Tiroides aumentada de tamaño. No se observa lesiones óseas destructivas.

Impresión diagnóstica:
Adenopatías mediastínicas y cervicales inferiores bilaterales. Bocio difuso. Leve enfisema pulmonar. Ateromatosis aórtica.